TC DE TÓRAX
HALLAZGOS: Arbol traqueobronquial principal permeable. No se observa focos de condensación. No se observa derrame pleural. Escasas densidades reticulares periféricas en el segmento posterior del lóbulo superior derecho y nódulos inferiores, de aspecto inespecífico. Las estructuras vasculares mediastínicas no presentan alteraciones, salvo abundantes placas calcificadas en las paredes aórticas. Tronco de la arteria pulmonar de calibre normal. No se observa defectos de llene sugerentes de trombo en arterias pulmonares hasta el nivel segmentario. Cámaras cardiacas de tamaño normal. Calcificaciones en arterias coronarias.